Antecedentes:
Enfermedad severa de 1 vaso. Examen preoperatorio.

Descripción de hallazgos:
Tráquea y bronquios permeables. No se observan focos de condensación. Nódulo de 6 mm en el lóbulo medio (imagen 168). No se observa derrame pleural. Aorta torácica de trayecto y calibre conservado. Placas de calcio escasas en el cayado y aorta descendente. En la aorta ascendente no se observan placas de calcio. Calcificaciones en arterias coronarias. Corazón con prominencia del VI. No se observan adenopatías hiliares o mediastínicas. Estructura ósea sin lesiones destructivas o infiltrativas.

Impresión:
Pequeño nódulo pulmonar derecho inespecífico. Aterosclerosis aórtica y coronaria.